Tomografía computada de tórax

Hallazgos:
Tubo endotraqueal con su extremo distal a 38 mm de la carina. Sonda enteral con su extremo distal en estómago. Vía venosa central yugular derecha con su extremo distal en vena cava superior. Vía venosa central subclavia izquierda con su extremo distal también en vena cava superior. Árbol traqueo bronquial principal permeable. Condensación pulmonar en los segmentos basales del lobulo inferior derecho. Se identifica otra condensación a nivel de los segmentos basales del lobulo inferior izquierdo. Pequeño nódulo en vidrio esmerilado de 5 mm ubicado en el segmento posterior del lóbulo superior derecho. Derrame pleural laminar a izquierda y de leve a moderada cuantía a derecha, sin signos de loculación. Aorta torácica, arteria pulmonar y grandes vasos supraaórticos de calibres normales y permeables. No se observan linfoadenopatías mediastínicas. Corazón de tamaño normal, no se identifica derrame pericárdico.

Impresión:
Condensación pulmonar bibasal. Derrame pleural bilateral de cuantia leve. Pequeño nódulo en vidrio esmerilado lobar superior derecho, de naturaleza indeterminada.